HALLAZGOS:
Arteria pulmonar permeable, aumentada de calibre, mide 33 mm a nivel del tronco, adecuadamente contrastada. No se observan defectos de llenado sugerentes de tromboembolismo pulmonar. Aorta de calibre normal. Corazón de tamaño aumentado de tamaño. Derrame pericardico laminar. Adenopatías mediastínicas paratraqueales, subcarinales y en ventana aortopulmonar de hasta 17 mm. Traquea y bronquios principales permeables. Se observa compromiso pulmonar intersticial caracterizado por engrosamiento peribroncovascular, de septos interlobulillares y de las cisuras, con algunas áreas en vidrio esmerilado, asociado a leve derrame pleural bilateral.

IMPRESIÓN:
Examen negativo para tromboembolismo pulmonar. Hallazgos compatibles con edema pulmonar con leve derrame pleural bilateral. Cardiomegalia. Signos de hipertensión pulmonar. Adenopatías mediastínicas inespecíficas.